TC de tórax
Hallazgos: Árbol traqueo-bronquial principal permeable, con algunas secreciones traqueales y bronquios fuente. Engrosamiento bronquial difuso bilateral. Micronódulos centrolobulillares en vidrio esmerilado en lóbulos superiores. Pequeños nódulos calcificados bilaterales, benignos. Enfisema paraseptal sustancial con predominio en campos pulmonares derechos. Focos de relleno alveolar y vidrio esmerilado periféricos en los segmentos basal posterior y basal lateral del lóbulo inferior derecho, asociado algunas densidades centrolobulillares en vidrio esmerilado. No se observa nódulos de morfología sospechosa. Superficies pleurales y pericardio sin alteraciones. Corazón de tamaño normal. Ateromatosis coronaria. Grandes vasos mediastínicos de calibre conservado. No observo adenopatías mediastínicas, hiliares ni axilares. Esqueleto torácico sin lesiones de aspecto agresivo.
Impresión: Focos de relleno alveolar y vidrio esmerilado en el lóbulo inferior derecho, de aspecto inflamatorio - infeccioso. Enfisema pulmonar y signos de bronquiolitis respiratoria, posiblemente en relación con hábito tabáquico. Ateromatosis coronaria.